TC de tórax

Descripción de hallazgos:
Arbol traqueobronquial principal permeable. En el parénquima pulmonar se confirma la existencia de un compromiso difuso caracterizado por foco de aumento de la densidad en vidrio esmerilado, pequeños focos periféricos de relleno alveolar y bronquiectasias por tracción, sin panalización. También se observa algunas líneas e interfases irregulares. En los cortes realizados en espiración no se demostró atrapamiento aéreo. No hay signos de derrame pleural. Corazón de tamaño normal, hay calcificaciones en las arterias coronarias. La aorta torácica es de calibre normal. Arteria pulmonar de calibre normal, permeable. Adenopatías en ambos hilios pulmonares, y en la ventana aortopulmonar, ésta última mide 12 mm de diámetro menor, también hay subcarinales. No observo derrame pericárdico. No observo derrame pleural. Esófago torácico de características normales. En los cortes de abdomen superior demuestran signos de esteatosis hepática.

Impresión:
Enfermedad pulmonar difusa, con predominio de vidrio esmerilado, y elementos de fibrosis, lo que sugiere daño alveolar difuso, entre sus etiologías está el daño pulmonar por drogas y la exacerbación aguda de enfermedad pulmonar difusa persistente. Ateromatosis de las arterias coronarias. Esteatosis hepática difusa.